Informe de TC de tórax

Hallazgos:
Artefacto de movimiento respiratorio que limita parcialmente el estudio. Vía aérea central permeable. Opacidades en vidrio esmerilado parcheadas predominantemente periféricas asociadas a focos de condensación de distribución subpleural en banda, que comprometen todos los lóbulos pulmonares, en mayor medida los inferiores. Nódulo sólido de 4 mm en segmento apicoposterior del LSI (imagen 140). Superficies pleurales y pericardio sin alteraciones. Corazón de tamaño normal. Calcificaciones coronarias. Aumento de calibre del tronco de la arteria pulmonar, mide 33 mm. Resto de grandes mediastínicos de calibre normal, con placas cálcicas en aortay troncos supraaórticos. No se observa adenopatías mediastínicas. Pequeña hernia hiatal. Nódulo tiroideo izquierdo de 6 mm. No se observa lesiones óseas de aspecto agresivo. Cambios degenerativos de la columna cervical baja y dorsal.

Impresión:
Hallazgos pulmonares altamente sugerentes de neumonía por COVID-19. Dilatación de la arteria pulmonar, que puede traducir hipertensión pulmonar. Ateromatosis aortocoronaria y de troncos supraaórticos. Pequeña hernia hiatal y nódulo tiroideo izquierdo.